INFORME DE TC DE TÓRAX
DESCRIPCIÓN DE HALLAZGOS: Raíz aórtica de morfología tricúspide, con los siguientes diámetros: Anillo 22 mm. Senos 28 mm. Unión seno tubular 18 mm. Aorta ascendente tubular 20 mm. Arco aórtico de calibre normal con origen convencional de los troncos. Aorta descendente de calibre normal. No hay signos de hematoma mural, disección aórtica ni úlcera penetrante. Corazón de tamaño normal. Moderado derrame pericárdico. Derrame pleural bilateral escaso. Moderado edema del tejido adiposo mediastínico, y cervical inferior, sin evidenciar colecciones. Tubo traqueal bien posicionado, bronquios principales permeables, condensación atelectásica con broncograma aéreo de ambos lóbulos inferiores. Neumotórax bilateral de leve cuantía, no hay desplazamiento de estructuras mediastínicas. Sonda enteral por esófago torácico con extremo distal a nivel de abdomen. Tubos de drenaje pleural bilaterales. Inmovilización con barras y tornillos de la columna dorsal. Tronco y ramas principales de la aorta arteria pulmonar de calibre conservado sin evidencia de tromboembolismo.
IMPRESIÓN: Examen negativo para síndrome aórtico agudo, tampoco se evidencia tromboembolismo pulmonar. Moderado derrame pericárdico, derrame pleural bilateral leve, neumotórax leve. Condensaciones atelectasias en ambas bases pulmonares. Cambios postquirúrgicos en la columna dorsal. Edema de las partes blandas del cuello y en mediastino, posiblemente post quirúrgico.